Descripción de hallazgos: Se logra adecuada opacificación de la arteria pulmonar, la que es de calibre normal a nivel de su tronco principal. (20mm). No se observa defecto de llene sugerentes de trombos. Linfonodos mediastínicos de tamaño dentro de límites normales. Traquea y bronquios principales permeables. Atelectasias en ambas bases, especialmente en el lóbulo inferior derecho, y en los vértices de pequeño tamaño. No se observa derrame pleural ni neumotórax. Corazón de tamaño normal. No hay derrame pericardio.
Impresión: Examen negativo para tromboembolismo pulmonar.